TC DE TÓRAX
HALLAZGOS: Tráquea, vía aérea central permeable. Abundante opacidades centro lobulillares en árbol brote y pequeños focos de condensación en ambos lóbulos inferiores, más abundantes hacia los segmentos posteriores, donde además existe atelectasias planas. Tubo traqueal bien posicionado. No hay derrames pleural ni pericárdico. La aorta y la arteria pulmonar son de calibre normal. Corazón de tamaño conservado. Vía venosa central a izquierda con extremo distal insinuado en la vena cava superior. Sonda enteral por esófago torácico, con extremo distal dirigido hacia el abdomen.
IMPRESIÓN: Opacidades descritas en lóbulos inferiores impresionan corresponder a bronco neumonía, probablemente asociado a fenómeno de aspiración.